Informe de TC de tórax

Hallazgos:
Árbol traqueo-bronquial principal permeable. Tubo traqueal bien posicionado. Cambios postquirúrgicos con ascenso cólico a hemitórax derecho, que determina atelectasia parcial de LSD, LM y LID. Condensación - atelectasia basal izquierda. Vidrio esmerilado leve, con opacidades nodulares irregulares difusas de aspecto inflamatorio. Superficies pleurales y pericardio sin alteraciones. Leve derrame pleural bilateral. Corazón de tamaño normal. Calcificaciones coronarias y del anillo mitral. Aorta de calibre normal, con placas calcificadas. Tronco de la pulmonar de 36 mm. Signos de trombosis crónica de la vena subclavia derecha. No se observa adenopatías mediastínicas. Esqueleto torácico sin lesiones traumáticas ni infiltrativas evidentes. Osificación entre 8vo y 9no arco costal derecho. Líneas venosas yugular derecha y subclavia izquierda con extremos en VCS.

Impresión:
Atelectasia parcial del pulmón derecho. Condensación - atelectasia basal izquierda. Opacidades nodulares irregulares difusas de aspecto inflamatorio. Dilatación del tronco de la arteria pulmonar. Puede estar en contexto de hipertensión arterial pulmonar. Signos de trombosis crónica de la vena subclavia derecha. Ateromatosis aorto-coronaria y de la válvula mitral.